INFORME DE TC DE TÓRAX
HALLAZGOS: Árbol traqueobronquial principal permeable. Divertículo traqueal posterolateral derecho. Leve dilatación bronquial cilíndrica bibasal. No se observa focos de condensación. Nódulo sólido de 2 mm en el segmento superior del lóbulo inferior derecho (imagen 161). Otro nódulo sólido de 3 mm en el segmento basal posterior del lóbulo inferior izquierdo (imagen 275). Nódulo sólido de 3 mm, poligonal en segmento anterior de lóbulo superior derecho (imagen 153), y otro en el segmento apicoposterior del lóbulo superior izquierdo (imagen 123), sugerentes de linfonodos intrapulmonares. Trazas enfisema centrolobulillar y leve enfisema paraseptal en lóbulos superiores. No se observa derrame pleural. Corazón de tamaño normal. Pericardio sin alteraciones. Grandes vasos mediastínicos de trayecto y calibre conservados. No se observan adenopatías mediastínicas. En el esqueleto torácico no se observan lesiones óseas destructivas. Espondilosis dorsal. Nódulo tiroideo hipodenso izquierdo de 4 mm. Lesión focal hepática de aspecto quístico de 31 mm.
IMPRESIÓN DIAGNÓSTICA: Pequeños nódulos pulmonares de naturaleza indeterminada. Enfisema pulmonar leve. Nódulo tiroideo izquierdo.